Informe de TC de tórax

Hallazgos:
Se ha retirado el tubo pleural izquierdo. Vía área central permeable. Moderado a severo neumotórax izquierdo y leve derrame pleural ipsilateral, con colapso casi total del lóbulo inferior y língula. Al comparar con estudio radiográfico impresiona de mayor cuantía. Nódulo calcificado de 13 mm periférico del segmento basal posterior del lóbulo inferior izquierdo y calcificaciones pleurales. Estructuras mediastínicas en línea media. No se observa focos de condensación ni nódulos sospechosos. Grandes vasos mediastínicos de calibre y trayecto conservados. Pequeñas placas calcificadas en aorta ascendente. No se identifican adenopatías mediastínicas. Corazón de tamaño normal. Pericardio fino, sin derrame. Esqueleto sin lesiones traumáticas o infiltrativas. Enfisema y aumento de atenuación de partes blandas en relación a trayecto del tubo pleural retirado. Esteatosis hepática.

Impresión diagnóstica:
Moderado a severo hidroneumotórax izquierdo. Calcificaciones pleuro parenquimatosas izquierdas, que pueden estar en contexto de tratamiento previo con pleurodesis. Ateromatosis aórtica.